TC de tórax
Hallazgos: Árbol traqueo bronquial principal permeable. Tubo traqueal bien posicionado. Extenso compromiso pulmonar difuso caracterizado por áreas de relleno alveolar de distribución peri bronquial, difusamente distribuidas en ambos campos y extensas áreas de aumento de la densidad en vidrio esmerilado comprometiendo principalmente los segmentos anteriores en los lóbulos superiores, lóbulo medio y língula. No se observa áreas de cavitación. Hay un derrame pleural bilateral de leve cuantía mayor a derecha. El mediastino, la aorta y la arteria pulmonar presentan calibre normal. Corazón de tamaño normal. No hay alteraciones en el pericardio. Esófago torácico con sonda enteral dirigida hacia el abdomen. Adenopatías para traqueales inferiores y sub carinales.
Impresión: Compatible con bronconeumonia.